Tomografía computada de tórax

Hallazgos:
Vía aérea principal permeable. No se observa condensación. Nódulo pulmonar sólido poligonal de 5 mm en el lóbulo medio (imagen 200) y otro de 6 mm adosado a la cisura, sin cambios, con aspecto del linfonodos intrapulmonares. No nódulos pulmonares sospechosos. Superficies pleurales y pericardio sin alteraciones. Grandes vasos del mediastino permeables y de calibre normal. Corazón de tamaño normal. No se identifican linfonodos mediastínicos mayores 10 mm. Esqueleto torácico sin lesiones de aspecto agresivo.

Impresión:
Estudio sin evidencia de diseminación de primario conocido.